Hallazgos:
Aorta torácica permeable y de calibre conservado, sin identificarse engrosamientos parietales, hematomas intramurales ni flap de disección. Tenues placas de ateroma marginales en cayado aórtico y aorta descendente. Calcificaciones en los velos de la válvula aórtica. Vasos supra aórticos de normal emergencia, sin imágenes sugerentes de estenosis. Tronco celíaco, arteria mesentérica superior y ostium de ambas arterias renales, permeables, sin imágenes sugerentes de hematoma ni disección. El tronco de la arteria pulmonar mide 25 mm, dentro de límites normales. Ramas intrapulmonares permeables, sin evidencia de tromboembolismo pulmonar. Árbol tráqueo-bronquial principal permeable. No se observan focos de condensación. Fenómenos hipoventilatorios en las zonas declive de ambos campos pulmonares. No se observan focos de condensación ni nódulos de aspecto sospechoso. No se observa derrame pleural. Corazón de tamaño normal. Pericardio sin alteraciones. No se observan linfonodos mediastínicos mayores a 10 mm. No se observan lesiones óseas torácicas traumáticas ni destructivas. Hernia hiatal por deslizamiento.

Impresión:
Examen negativo para tromboembolismo pulmonar y síndrome aórtico agudo. Ateromatosis aórtica. Esclerosis calcificada de la válvula aórtica. Hernia hiatal.